TC de tórax
Hallazgos: Vía aérea principal permeable. Enfisema centrolobulillar y paraseptal de predominio en ambos lóbulos superiores. Opacidades reticulares subpleurales bilaterales, asociadas a bronquiolectasias por tracción y escasa regiones con panalización, las cuales tienen un predominio basal y periférico. Al comparar con cortes de tórax de una TC de abdomen del año 2013, se aprecia progresión de los cambios fibróticos pulmonares. No hay foco de condensación. No hay nódulos sospechosos. Superficie pleural y pericárdica sin alteraciones. No hay linfonodos mediastínicos mayores a 10 mm. Corazón de tamaño normal. Grandes vasos mediastínicos de calibre normal. Placas de ateroma calcificadas aórticas y coronarias. Esqueleto óseo sin lesiones destructivas. Cambios degenerativos de la columna dorsal. Hígado de bordes nodulares y romos, con parénquima heterogéneo. Bazo aumentado de tamaño. Estructuras vasculares dilatadas y tortuosoas periesplénicas y renales. Adenopatías en el hilio hepático y en el ligamento gastrohepático. Vesícula distendida, de pared fina y con un cálculo calcificado en su interior.
Impresión diagnóstica: Enfisema pulmonar asociado a fibrosis. Ateromatosis aórtica y coronaria. Daño hepático crónico con signos de hipertensión portal. Colelitiasis.